Informe de TC de tórax
Hallazgos: Vía aérea principal permeable. No se observa focos de condensación. Opacidades en vidrio esmerilado en los lóbulos inferiores, algo confluentes, de predominio periférico, con un fino respeto subpleural, impresionan comprometer menos de un 15% de la superficie del parénquima. No se observa panalización. No se identifica nódulos sospechosos. No se observa derrame pleural. Superficie pleural lisa. Grandes vasos mediastínicos de calibre normal, en particular, el tronco de la arteria pulmonar es de calibre normal, mide 21 mm. Corazón de tamaño normal, sin derrame pericárdico. No se identifica adenopatías. Calcificación gruesa las partes blandas de la región axilar izquierda, posiblemente linfonodo calcificado. Esqueleto torácico sin lesiones de aspecto agresivo.
Impresión: Vidrio esmerilado en lóbulos inferiores, que puede traducir enfermedad pulmonar difusa leve en contexto de enfermedad de base, o ser de origen inflamatorio.